TOMOGRAFÍA COMPUTADA DE TÓRAX

HALLAZGOS:
Tráquea y bronquios permeables, de calibre normal. Parénquima pulmonar de estructura normal, sin nódulos mayores de 3 mm ni focos de condensación. Leve enfisema pulmonar centrolobulillar y paraseptal. Placas pleurales izquierdas con gruesas calcificaciones, sin cambios al comparar con estudio anterior. Placa pleural derecha, también sin cambios. Grandes vasos de trayecto y calibre normal. Corazón de tamaño normal. Pericardio sin alteraciones. Linfonodos hiliares y mediastínicos normales.

IMPRESIÓN:
Placas pleurales bilaterales mayores a izquierda, sin cambios al comparar con estudio anterior. Leve enfisema pulmonar.